Hallazgos:
Tráquea y bronquios principales permeables. Engrosamiento parietal bronquial difuso mayor en el segmento posterior del lóbulo superior derecho y en el basal posterior del lóbulo inferior izquierdo , asociadas a imágenes de relleno alveolar parcialmente confluentes e imágenes de vidrio esmerilado conformando focos de condensación bilobares. Derrame pleural bilateral, moderado a severo a derecha y leve a izquierda. Corazón aumentado de tamaño a expensas de ambas cámaras cardíacas. No se visualizan derrame pericárdico. Tronco arteria pulmonar mide 38 mm. Ateromatosis cálcica de troncos supraaórticos y aorta y arterias coronarias. Adenopatías mediastínicas múltiples, las de mayor tamaño en situación paratraqueal y subcarinal de de hasta 17 mm. Esqueleto torácico sin lesiones infiltrativas evidentes. Cambios degenerativos multisegmentarios. Marcapasos unicameral con electrodo con extremo distal en ventrículo izquierdo.

Impresión:
Focos de condensación bilaterales, más acentuados en segmento posterior del lóbulo superior derecho y basal posterior del lóbulo inferior izquierdo asociado a derrame pleural bilateral moderado a severo a derecha y leve a izquierda. Puede ser de origen inflamatorio-infeccioso. Cardiomegalia global. Signos de hipertensión pulmonar. Adenopatías mediastínicas que impresionan de origen reactivo. Ateromatosis cálcica de troncos supraaórticos, aorta y arterias coronarias.